TC DE TÓRAX

DESCRIPCIÓN DE HALLAZGOS:
Adecuada opacificación de arterias pulmonares. No se identifican defectos intraluminales sugerentes de tromboembolismo pulmonar. Ocupación del lumen de bronquios en segmento basal posterior del lóbulo inferior derecho, asociado a foco de condensación en dicho segmento y liquido pleural laminar. Bulas apicales bilaterales, de hasta 25mm. Algunas adenopatias mediastínicas peritraqueales, subcarinales e hiliar derecha de hasta 16 mm. Grandes vasos mediastínicos de trayecto y calibre normal, evidenciándose placas de ateroma, algunas calcificadas a nivel aórtico y subclavio izquierdo. Tronco de arteria pulmonar dentro de limites normales Corazón de tamaño normal, con adecuada relación entre sus cámaras. Calcificaciones coronarias. No se evidencian fracturas costales en ventana ósea. Esófago con limitacion en su evaluacion por escasa distensión, pudiera existir un aparente engrosamiento parietal en esófago proximal.

IMPRESIÓN:
Examen sin hallazgos sugerentes de TEP Condensación pulmonar basal derecha subsegmentaria. Bulas apicales bilaterales. Imagen sugerente de engrosamiento parietal esofagico proximal y medio. De estimarse necesario clinicamente se sugiere estudiar dirigidamente vía endoscópica. Adenopatías mediastínicas de leve cuantía. Ateromatosis calcica aórtica, coronaria y subclavia izquierda.